TC de tórax

Descripción de hallazgos:
Artefacto de movimiento respiratorio. Vía aérea principal permeable. El foco de condensación y atelectasia del lóbulo inferior derecho ha disminuido de tamaño, el del lóbulo inferior izquierdo persiste de similares características. Los múltiples nódulos y opacidades pulmonares bilaterales previamente descritas no han variado significativamente. Derrame pleural bilateral, con contornos convexos y baja densidad, que ha aumentado levemente de cuantía. Catéter tipo Pigtail en espacio pleural derecho con extremo en la región posteromedial. Estructuras del mediastino sin cambios significativos. Catéter central derecho insinuado en aurícula derecha. Sonda enteral con extremo infradiafragmático.

Impresión diagnóstica:
Focos de condensación bibasales, con leve disminución de tamaño del derecho. Nódulos y opacidades pulmonares bilaterales sin cambios. Derrame pleural bilateral con signos de loculación, de leve mayor cuantía.